Informe de TC de tórax
Descripción de hallazgos: Árbol tráqueo-bronquial principal permeable. Grandes vasos mediastínicos de trayecto y calibre normal. Pulmones bien insuflados, sin imágenes de condensación ni nódulos. Áreas en vidrio esmerilado en zona dependiente de bases pulmonares probablemente por hipo ventilación. No se observa derrame pleural. No se observa linfonodos mediastínicos aumentados de tamaño. Linfonodo calcificado hiliar izquierdo. Corazón de tamaño normal. Aorta con calcificaciones parietales. Cambios degenerativos de columna dorsal.
Impresión diagnóstica: Examen sin evidencias de diseminación intratoracica de su enfermedad de base. Ateromatosis aortica.